TC de tórax

Descripción de hallazgos:
Árbol traqueobronquial principal permeable. Destaca engrosamiento de las paredes bronquiales para lóbulo superior derecho, asociado a múltiples opacidades, algunas nodulares, en vidrio esmerilado de predominio peribroncovascular. El nódulo subpleural en el segmento apical del lóbulo superior derecho (imagen 38) ha aumentado levemente de tamaño, mide actualmente 8 mm (previo 7 mm). Otro nódulo del lóbulo superior derecho (imagen 58) se mantiene estable. Superficies pleurales y pericardio sin alteraciones. Corazón de tamaño normal. Grandes vasos mediastínicos de trayecto y calibre normales. No se observa linfonodos mediastínicos aumentados de tamaño. Adenopatía axilar izquierda de 18 mm. Cambios postquirúrgicos de mastectomía total izquierda. Calcificación mamaria derecha de 4 mm, sin cambios. Esqueleto torácico sin lesiones traumáticas ni infiltrativas evidentes. Aumento difuso de tamaño de la glándula tiroides.

Impresión:
Vidrio esmerilado del lóbulo superior derecho, de aspecto inflamatorio - infeccioso. Nódulos pulmonares en lóbulo superior derecho, estables. Adenopatía axilar izquierda, inespecífica. Bocio.